TOMOGRAFÍA COMPUTADA DE TÓRAX
HALLAZGOS: Traquea y bronquios principales permeables. Pulmones hiperinsuflados, con extenso enfisema centrolobulillar y paraseptal bilateral, mayor en los lóbulos superiores. Opacidades mal delimitadas en los segmentos apical del lóbulo superior derecho, apico posterior del lóbulo superior izquierdo de aspecto cicatricial. En el segemnto lingular superior se observa un foco de ocupación del espacio aéreo de morfología nodular, peribronquial mal delimitado de 31 mm. aprox. Se identifican algunos nódulos subpleurales y otros nódulos de hasta 4 mm. en los segmentos respetados de parénquima pulmonar. Derrame pleural izquierdo de leve cuantía y laminar derecho. Grandes vasos mediastínicos de calibre y trayecto normales. No se observa linfonodos mediastínicos aumentados de tamaño. Corazón de tamaño normal. Linfonodos hiliares bilaterales levemente aumentados de tamaño Reservorio de quimioterapia con catéter con extremo distal en vena cava superior.
IMPRESIÓN: Opacidades nodulares bilaterales de aspecto cicatricial. Foco de condensación en la língula . Extenso enfisema pulmonar. Adenopatías hiliares bilaterales. Leve derrame pleural bilateral.